Descripción de hallazgos: El estudio presenta artefactos de movimiento respiratorio, lo cual disminuye la calidad de la imagen. Tubo endotraqueal a 5 cm de la carina. Moderada cantidad de secreciones bronquiales, a izquierda generan oclusión del bronquio fuente y ramas principales. El parénquima pulmonar presenta focos de condensación que comprometen los segmentos apical y posterior del lóbulo superior derecho y en el lóbulo medio. Múltiples nódulos de distribución aleatoria, no confluentes, periféricos, de distintos tamaños, de los cuales mayoría presenta cavitaciones y halo de vidrio esmerilado. Atelectasia parcial del lóbulo inferior derecho y completa del lóbulo inferior izquierdo. Derrame pleural moderado bilateral, mayor a izquierda. No se identifica signos de organización. Linfonodos paratraqueales altos e pretraqueales inferiores derechos de hasta 9 mm. Grandes vasos mediastínicos de calibre y trayecto normal. Ateromatosis de la aorta descendente. Corazón de tamaño aumentado. No se identifica derrame pericárdico. Calcificaciones en arterias coronarias. Esófago con sonda enteral en su interior, avanzada a abdomen. Estructuras óseas visibles destaca elementos degenerativos de columna vertebral dorsal.
Impresión diagnóstica: Focos de condensación bilaterales y nódulos pulmonares bilaterales cavitados, que son sugerentes de embolías sépticas. En el diagnóstico diferencial considerar vasculitis. Derrame pleural bilateral moderado, mayor a izquierda. Atelectasia lobar inferior izquierda, con signos de obstrucción bronquial por secreciones. Ateromatosis aortocoronaria. Cardiomegalia.